Descripción de hallazgos: Árbol traqueo-bronquial principal permeable. Focos de condensación peribroncovasculares y periféricos en el lóbulo inferior derecho, identificando una imagen nodular perihiliar de aproximadamente de 14 mm en segmento superior del lóbulo inferior izquierdo, con centro cavitado (imagen 157). Pequeñas imágenes de aspecto quístico de hasta 6 mm en el lóbulo inferior derecho (imagen 171). Algunos nódulos pulmonares subpleurales en segmento posterior del lóbulo inferior derecho de hasta 8 mm. Múltiples opacidades en vidrio esmerilado perihiliares y periféricas bilaterales, algunas de distribución en centrolobulillar. Mínimo enfisema paraseptal. Superficies pleurales y pericardio sin alteraciones. Corazón de tamaño normal. Grandes vasos mediastínicos de trayecto y calibre normales. No se observa linfonodos mediastínicos aumentados de tamaño. Esqueleto torácico sin lesiones destructivas ni infiltrativas evidentes.
Impresión: Focos de condensación en el lóbulo inferior izquierdo asociado a una imagen nodular de aspecto cavitado quistes pulmonares derechos y opacidades en vidrio esmerilado bilaterales, hallazgo que sugieren compromiso inflamatorio-infeccioso por germen oportunista. Considerar Pneumocystis jirovecii.